Informe de TC de tórax

Hallazgos:
Examen técnicamente adecuado, con buena opacificación de la arteria pulmonar y sus ramas. No se observan defectos de llene en el árbol arterial pulmonar compatibles con trombos. Tronco de la arteria pulmonar de 24 mm de diámetro. Cámaras cardiacas de tamaño conservado, con relación VD/VI < 1. Grandes vasos mediastínicos sin alteraciones. No se observan linfonodos mediastínicos aumentados de tamaño. Superficies pleurales y pericardio sin alteraciones. Árbol traqueo-bronquial principal permeable. Múltiples focos en vidrio esmerilado asociados a engrosamiento del intersticio intralobulillar dando patrón en empedrado en lóbulos superiores y medio. Condensaciones - Atelectasias de los segmentos basales de ambos lóbulos inferiores. Bandas parenquimatosas en los lóbulos superiores. Esqueleto torácico sin lesiones. Incidentalmente se identifica disminución difusa de la densidad del parénquima hepático, sugerente de esteatosis.

Impresión diagnóstica:
Examen sin evidencias de tromboembolismo pulmonar. Hallazgos descritos en el parénquima pulmonar son altamente sugerentes de neumonía por covid-19. Esteatosis hepática.